Informe de TC de tórax

Hallazgos:
Árbol traqueo-bronquial principal permeable. Engrosamiento de paredes bronquiales, algunos bronquiolos dilatados e impactaciones mucosas bilaterales. Enfisema pulmonar de predominio paraseptal bilateral, con formación de algunas bulas apicales. Discretas áreas subpleurales de retículo fino y focos parcheados de vidrio esmerilado. En lóbulo superior derecho, opacidades nodulares mal definidas en vidrio esmerilado de 3 mm (imagen 63), de 6 mm (imagen 113) y 5 mm (imagen 138). Nódulo en vidrio esmerilado de 8 mm en el segmento apicoposterior de lóbulo superior izquierdo (imagen 112). Nódulos pulmonares izquierdos sólidos de hasta 4 mm (Imágenes 71, 132, 174, 161 y 224). Nódulo poligonal paracisural izquierdo de 6 mm, con aspecto de linfonodo intrapulmonar. No se observa focos de condensación, derrame pleural ni neumotórax. Pericardio sin alteraciones. Corazón de tamaño normal. Grandes vasos mediastínicos de trayecto y calibre normales. Placas ateromatosas calcificadas en aorta y vasos supra-aórticos. No se observa linfonodos mediastínicos aumentados de tamaño. Esqueleto torácico con lesiones multisegmentarias que impresionan degenerativas, sin lesiones destructivas. Hernia diafragmática posterior izquierda con contenido adiposo.

Impresión:
Enfisema pulmonar moderado y signos de enfermedad pulmonar intersticial inicial. Nódulos pulmonares bilaterales de naturaleza indeterminada, algunos en vidrio esmerilado, que se sugiere controlar en tres a seis meses. Bronquiectasias bilaterales. Ateromatosis de vasos aórticos y supra-aórticos